Informe de TC de tórax

Hallazgos:
Aneurisma de la aorta descendente en la unión toraco abdominal, con una extensión de aproximadamente 8,3 cm.. con su extremo distal nivel de la emergencia de la arteria mesentérica superior, a 1,5 cm de la emergencia de la arteria renal derecha y a 2 cm de la emergencia de la arteria renal izquierda. En relacion a este aneurisma se observa un flap de disección con amplio punto de entrada y reentrada proximal y distal. El diámetro maximo del aneurisma es de aproximadamente 6,7 cm, correspondiendo al falso lumen aproximadamente 4,9 cm. El falso lumen se observa parcialmente trombosado. El tronco celíaco emerge del lumen verdadero. El lumen aortico mide aproximadamente 2,9 cm proximal al aneurisma y 2,8 distal al aneurisma. El árbol traqueo bronquial principal se observa permeable. Cámaras cardiacas de tamaño normal. Calcificaciones en arterias coronarias. No se observa foco de condensación. Escasas imágenes de enfisema en ambos pulmones, distribuidos fundamentalmente en los lóbulos superiores. Pequeño nódulo calcificado en el segmento basal posterior del lóbulo inferior izquierdo. Pequeña hernia diafragmática posterior bilateral.

Impresión:
Aneurisma de aorta descendente toracoabdominal.